INFORME DE TC DE TÓRAX
HALLAZGOS: Árbol traqueo-bronquial principal permeable. Bandas de aspecto cicatricial en el segmento ápico-posterior y nódulos pulmonares calcificados en lóbulo superior izquierdo, sin cambios respecto a exámenes previos. Ya no están presentes las opacidades en vidrio esmerilado ni condensaciones descritas en exámenes anteriores. Superficies pleurales y pericardio sin alteraciones. Corazón de tamaño normal. Grandes vasos mediastínicos de trayecto y calibre normales, permeables. No se observa linfonodos mediastínicos mayores a 10 mm. Esqueleto torácico sin lesiones traumáticas ni infiltrativas evidentes. Espondilosis dorsal multisegmentaria. Pequeña hernia hiatal por deslizamiento.
IMPRESIÓN DIAGNÓSTICA: Resolución de las opacidades en vidrio esmerilado bilaterales. Pequeña hernia hiatal.